TC de tórax
Descripción de hallazgos: Árbol traqueo-bronquial principal permeable. Leve dilatación bronquial cilíndrica en las bases pulmonares. No se observa imágenes de condensación. Pequeño nódulo pulmonar en el segmento lateral del lóbulo medio que mide 5 mm (imagen 142), compatible con linfonodo intrapulmonar y otro nódulo en el segmento basal posterior del lóbulo inferior izquierdo (imagen 180), sin cambios. Pequeño nódulo de 5 mm en segmento basal lateral del lóbulo inferior (imagen 197), que previamente medía 3 mm. Superficies pleurales y pericardio sin alteraciones. Corazón de tamaño normal. Grandes vasos mediastínicos de calibre y trayecto conservados. No se identifica linfonodos mediastínicos aumentado de tamaño. No se observa lesiones óseas infiltrativas ni destructivas. Cambios degenerativos de la columna dorsal.
Impresión: Pequeños nódulos pulmonares basales izquierdos, de naturaleza indeterminada, uno de ellos de discreto mayor tamaño.